DESCRIPCIÓN DE HALLAZGOS:
Traquea y vía aérea central permeables. En el parénquima pulmonar se advierte resolución del patrón del relleno alveolar multifocal que era visible en estudio previo, como compromiso residual del cual solo es visible una leve distorsión de la arquitectura pulmonar, con agrupamiento de estructuras bronco-vasculares hacia anterior, en lóbulo superiores, língula y lóbulo medio, asociado a algunas bronquiectasias, también existe leve enfisema. En ambos lóbulos superiores hay pequeños nódulos pulmonares, de entre 4 y 5 mm, que no eran distinguibles del compromiso pulmonar difuso en el estudio previo disponible. La aorta y la arteria pulmonar son de calibre normales. Corazón de tamaño normal. Calcificaciones coronarias. No observo adenopatías mediastínicas. A nivel del arco posterior y la cabeza de la décima costilla derecha se aprecia una lesión ósea esclerótica, de bordes mal definidos, con una fractura parcialmente consolidada asociada y engrosamiento de las partes blandas adyacentes, sugerente de un implante óseo. La vértebra D12 se aprecia acuñada hacia anterior y de densidad muy heterogénea.

IMPRESIÓN:
Resolución del patrón de relleno alveolar multifocal. Pequeños nódulos pulmonares en lóbulos superiores. Lesiones óseas costal y vertebral dorsal, esta última con fractura flexo-compresiva asociada, no evidentes en estudio previo, sugerente de implantes óseos de primario conocido. Enfisema pulmonar de carácter leve a moderado. Bronquiectasias y discreta alteración de la arquitectura pulmonar, de aspecto fibroso cicatricial.